TC de tórax
Hallazgos: Examen técnicamente adecuado, con buena opacificación de la arteria pulmonar y sus ramas. No se observan defectos de llene en el árbol arterial pulmonar compatibles con trombos. Tronco de la arteria pulmonar de 25 mm de diámetro. Cámaras cardiacas de tamaño conservado, con relación VD/VI < 1. Grandes vasos mediastínicos sin alteraciones. No se observan linfonodos mediastínicos aumentados de tamaño. Superficies pleurales y pericardio sin alteraciones. Neumotórax de leve cuantía a izquierda. Árbol traqueo-bronquial principal permeable. No se identifican imágenes de condensación ni nódulos. Esqueleto torácico sin lesiones traumáticas ni infiltrativas evidentes. En cortes de abdomen superior se identifican cambios postquirúrgicos de bypass gástrico.
Impresión: Examen sin evidencias de tromboembolismo pulmonar. Neumotórax izquierdo leve. Se comunica directamente a medico tratante de UCI coronaria Dr. [NOMBRE], diagnostico de neumotórax a las 13:20 hrs,